Informe de TC de tórax

Hallazgos:
Numerosos nódulos pulmonares bilaterales de distribución al azar y de diferentes tamaños. Se miden 5 lesiones nodulares de mayor tamaño, cuatro de ellos en el lóbulo inferior izquierdo de 1,8 cm, 1,7 cm, 2,7 cm, 1,9 cm, 1,6 cm y una en el lóbulo superior derecho de 1,5 cm. El árbol traqueo bronquial principal se observa permeable. Las estructuras vasculares mediastínicas no presentan alteraciones. No se observa linfonodos mediastínicos aumentados de tamaño. Cámara cardiaca de tamaño normal. No se observa peri cárdico. No se observa derrame pleural.

Impresión:
Nódulos pulmonares bilaterales compatibles con metástasis.